TC de tórax

Descripción de hallazgos:
Tráquea y bronquios principales permeables. En el parénquima pulmonar se advierte innumerables nódulos, de distribución al azar en ambos campos pulmonares. Nódulos de mayor tamaño corresponden a un nódulo de 11 mm en el segmento lingular inferior (en estudio previo: 11 mm), un nódulo de 6 mm adyacente a la cisura mayor derecha (en estudio previo: 6 mm). Un nódulo de 7 mm del lóbulo inferior izquierdo (en estudio previo: 6 mm), y un nódulo paravertebral de 6 mm en el lóbulo superior derecho (en estudio previo: 5 mm). No hay evidencias de compromiso pulmonar intersticial. La tráquea es permeable, mediastino libre de adenopatías. Ateromatosis cálcica aórtica pulmonar. Corazón de tamaño normal.

Impresión:
Control de neoplasia diseminada, que muestra persistencia de nódulos pulmonares bilaterales, con un leve crecimiento de algunos de ellos, según lo descrito.